Tomografía computada de tórax
Hallazgos: Vía aérea principal permeable. Engrosamiento de las paredes bronquiales. No se observa focos de condensación ni nódulos pulmonares de morfología sospechosa. Trazas de enfisema centrolobulillar y leve paraseptal. Pequeño nódulo subsólido de 3 mm en el segmento apical del lóbulo superior derecho (imagen 67). Tenue patrón de atenuación en mosaico pulmonar bilateral, con algunos lobulillos de atrapamiento aéreo. No se observa derrame pleural. Grandes vasos mediastínicos de calibre normal. Calcificaciones parietales aórticas y en troncos supraaórticos. Corazón de tamaño normal. Cambios de cirugía de revascularización miocárdica y stent en arteria coronaria DA. Densas calcificaciones en arterias coronarias. Pequeña hernia hiatal por deslizamiento. No se observa adenopatías. Alambres de esternotomía continuos. Marcapasos subcutáneo pectoral izquierdo, con extremos de electrodos en orejuela derecha y tercio apical del VD, este último aparentemente transmural, sin hematomas adyacentes ni derrame pericárdico. Secuelas de fracturas costales anteriores bilaterales. Cálculos calcificados en el lumen vesicular. Nódulo suprarrenal izquierdo, ovalado, de 29 mm, con densidad de 2 UH.
Impresión: Leve enfisema pulmonar. Ateromatosis aortocoronaria. Algunos signos obstructivos de la vía aérea pequeña. Pequeña hernia hiatal. Colelitiasis. Nódulo suprarrenal izquierdo con caracteres de adenoma. Pequeña perforación miocárdica del electrodo ventricular derecho, sin signos de complicación.